TC de tórax
Descripción de hallazgos: Árbol tráqueo-bronquial principal permeable. Pulmones bien insuflados, sin imágenes de condensación ni nódulos. Timo de aspecto tomográfico conservado. Grandes vasos mediastínicos de trayecto y calibre normal. No se observa derrame pleural ni pericárdico. No se observa linfonodos mediastínicos aumentados de tamaño. Corazón de tamaño normal. Esqueleto óseo sin evidencia de lesiones destructivas o infiltrativas.
Impresión diagnóstica: Examen sin hallazgos de significado patológico.